TC de tórax

Hallazgos:
Examen técnicamente adecuado, con buena opacificación de la arteria pulmonar y sus ramas. No se observan defectos de llene en el árbol arterial pulmonar compatible con trombos. El tronco de la arteria pulmonar mide 23 mm de diámetro. Las cámaras cardíacas son de tamaño conservado, con una relación VD - VI menor a 1. Grandes vasos mediastínicos de trayecto y calibre normales. Ateromatosis calcificada de arteria aorta y sus ramas coronarias y supraaórticas, así como también del origen de las arterias renales. No se observan linfonodos mediastínicos aumentados de tamaño. Derrame pleural derecho laminar. Vía aérea central permeable, con engrosamiento bilateral de las paredes bronquiales y fenómenos de impactación mucosa de la vía aérea periférica. Extenso enfisema pulmonar centrolobulillar y paraseptal bilateral, de predominio en lóbulos superiores, más acentuado a derecha. Bandas atelectásicas basales derechas. Densidades parenquimatosas retráctiles de aspecto residual apicales izquierdas. Nódulo sólido de 4 mm ubicado en el segmento basal antero - medial del lóbulo inferior izquierdo (img 214) . Leve disminución de altura del cuerpo vertebral T7.

Impresión diagnóstica:
Examen sin evidencia de tromboembolismo pulmonar. Enfisema pulmonar severo. Nódulo pulmonar izquierdo de naturaleza indeterminada. Ateromatosis aortocoronaria y de troncos supraaórticos.